TC de tórax
Hallazgos: Árbol tráqueo-bronquial principal permeable. Pulmones bien insuflados, sin imágenes de condensación ni nódulos mayores de 3 mm. No se observa derrame pleural. No se observa linfonodos mediastínicos aumentados de tamaño. Grandes vasos mediastínicos de trayecto y calibre normal. La aorta ascendente mide 24 mm y la descendente mide 20 mm. El tronco de la arteria pulmonar mide 26 mm. Corazón de tamaño normal.
Impresión: Examen sin hallazgos patológicos.